Informe de TC de tórax
Hallazgos: Vía aérea principal permeable. Condensación basal derecha. Dos nódulos subpleurales del segmento basal anterior del lóbulo inferior derecho, de hasta 6 mm. Nódulo de 3 mm en el segmento posterior del lóbulo superior derecho (imagen 71). Nódulo de 3 mm en el segmento basal posterior del lóbulo inferior derecho (imagen 119). Al menos 3 nódulos de hasta 3 mm en el lóbulo inferior izquierdo (imagen 98). Nódulo calcificado de 2 mm en el segmento lingular superior del lóbulo superior izquierdo (imagen 67). No se observa derrame ni engrosamientos pleurales. Cardiomegalia. Crecimiento auricular izquierdo. Calcificaciones en la válvula aórtica Leve cantidad de líquido pericárdico. Dilatación leve de la aorta ascendente, de hasta 40 mm de diámetro. Ateromatosis calcificada marginal de la aorta, tronco braquiocefálico y vena subclavia izquierda. Dilatación del tronco de la arteria pulmonar, mide hasta 35 mm de diámetro. No se identifican adenopatías en el mediastino. Espondilosis, discopatía degenerativa y artrosis facetaria multisegmentarias. Riñones normosituados, de grosor parenquimatoso disminuido.
Impresión: Pequeños nódulos pulmonares bilaterales de naturaleza indeterminada. Cardiomegalia. Signos de hipertensión pulmonar. Ateromatosis aórtica y leve dilatación de aorta ascendente.